TC DE TÓRAX
DESCRIPCIÓN DE HALLAZGOS: Vía aérea principal permeable. Focos de vidrio esmerilado extenso parcheada bilateral. Nódulo de 6 mm en el segmento basal posterior del lóbulo inferior izquierdo (imagen 96). No se observan focos de condensación. No se observa derrame ni engrosamientos pleurales. Corazón de tamaño normal. Calcificaciones de la válvula aórtica y de las arterias coronarias. Grandes vasos del mediastino de calibre normal. Ateromatosis aórtica cálcica. No se observa adenopatías mediastínicas. Adenopatías paracardíacas de hasta 6 mm. en el eje menor. No se observa lesiones óseas destructivas en el esqueleto torácico.
IMPRESIÓN: Focos de vidrio esmerilado bilateral inespecíficos, que podrían ser de origen inflamatorio. Adenopatías paracardíacas. Pequeño nódulo pulmonar inferior izquierdo de naturaleza indeterminada. Ateromatosis aorto-coronaria.